Descripción de hallazgos:
Árbol traqueo-bronquial principal permeable. Las opacidades tenues en vidrio esmerilado y en banda de los lóbulos inferiores persisten sin cambios. No se observa nódulos pulmonares. Corazón de tamaño normal. No se observa derrame pericárdico. Grandes vasos mediastínicos sin cambios. No se observa engrosamiento ni derrame pleural. No se observa linfonodos mediastínicos ni hiliares aumentados de tamaño. Remanente tímico?. Catéter de reservorio pectoral izquierdo con su extremo distal en vena cava superior. No se observa lesión ósea traumática ni destructiva en el esqueleto torácico.

Impresión:
Opacidades parenquimatosas de aspecto residual en lóbulos inferiores, sin cambios.